Informe de TC de tórax
Hallazgos: Vía aérea principal permeable. No se observa focos de condensación. Nódulo pulmonar sólido de 5 mm en el segmento basal lateral del lóbulo inferior derecho. Pequeños nódulos subpleurales bilaterales de hasta 6 mm. No se observa derrame pleural. Grandes vasos del mediastino permeables y de calibre normal. Corazón de tamaño normal. No se observa derrame pericárdico. Linfonodos mediastínicos de tamaño normal. Esqueleto torácico sin lesiones traumáticas o destructivas.
Impresión: Pequeños nódulos pulmonares bilaterales de naturaleza indeterminada.